Tomografía computada de tórax
Hallazgos: Tráquea y bronquios principales permeables. Pulmones sin imágenes de condensación. Nódulo pulmonar sólido, de bordes lisos, en el segmento apicoposterior del LSI, que mide 4 mm (Imagen 108). Superficies pleurales sin alteraciones. Corazón de tamaño normal, no se identifica derrame pericárdico. Grandes vasos mediastínicos de trayecto y calibre conservado. Placas de ateroma calcificadas en el arco aórtico y en vasos supraaórticos. No se observan linfonodos mediastínicos aumentados de tamaño. Esqueleto torácico sin lesiones de aspecto agresivo. Espondilosis T8-T9 y T9-T10.
Impresión: Sin evidencias de fibrosis o imágenes secuelares de covid. Ateromatosis aórtica y de vasos supraaórticos.